Informe de TC de tórax

Hallazgos:
Árbol traqueo-bronquial principal permeable. Discreto engrosamiento parietal bronquial. No se observa focos de condensación. Nódulo de 5 mm (imagen 219) en el segmento inferior de la língula. Muy tenues imágenes micronodulares centrolobulillares en vidrio esmerilado en la periferia de los lóbulos superiores, posiblemente en relación con hábito tabáquico. Mínimo enfisema pulmonar centrolobulillar. Superficies pleurales y pericardio sin alteraciones. Corazón de tamaño normal. Grandes vasos mediastínicos de calibre y trayecto normales. Placas de ateroma calcificadas en la aorta y en el origen de los vasos supraaórticos. No se observa linfonodos mediastínicos aumentados de tamaño. Esqueleto torácico sin lesiones traumáticas ni infiltrativas evidentes. El plano adiposo subcutáneo de la región posterior del hombro izquierdo se observa una masa ovalada sólida con áreas hipodensas de aproximadamente 59 mm en su diámetro mayor en el plano axial. Nódulos tiroideos hipodensos bilaterales y un nódulo calcificado en el lóbulo derecho. Vesícula distendida, con un cálculo calcificado de 35 mm.

Impresión:
Nódulo pulmonar en la língula, de naturaleza indeterminada. Ateromatosis aórtica. Nódulos tiroideos bilaterales. Colecistolitiasis. Tumor sólido en el plano adiposo subcutáneo del hombro izquierdo posterior, concordante con diagnóstico de referencia.